TC de tórax
Hallazgos: Examen técnicamente adecuado, con buena opacificación de la arteria pulmonar y sus ramas. Significativa menor representación de los estructuras vasculares en relación al lóbulo inferior derecho y de algunos segmentos basales del lóbulo inferior izquierdo con el uso de contraste. En particular se aprecia un defecto de llene adosado a la pared de la rama derecha de la arteria pulmonar previo su bifurcación y que se extiende hacia la rama interlobar para el lóbulo inferior derecho, con ausencia de flujo distal hacia ramas segmentarias. También se observa menor calibre de las ramas para los segmentos basales posterior y lateral del lóbulo inferior izquierdo, los cuales muestran menor paso del contraste. No se identifican otros defectos de llene categóricos en el árbol arterial pulmonar que sugieran trombos de aspecto agudo. Ausencia de representación de la vena pulmonar inferior izquierda. Numerosas arterias bronquiales dilatadas, las de mayor calibre de hasta 6 mm con origen en aorta torácica descendenteTambién existen colaterales que nacen del arco aórtico, de ambas arterias mamarias internas e incluso de una rama de la aorta abdominal que se origina adyacente a la arteria mesentérica superior. Aorta torácica de calibre normal. Tronco de la arteria pulmonar de 29 mm de diámetro. Corazón con leve dilatación ventricular derecha. No se observan trombos intracavitarios. Calcificaciones en vasos coronarios. No se observan linfonodos mediastínicos aumentados de tamaño. Pericardio sin alteraciones. No se observan derrame pleural. Hernia de Bochdalek izquierda con contenido adiposo, sin signos complicación. Árbol traqueo-bronquial principal permeable. Parénquima pulmonar sin imágenes de condensación. Discreto engrosamiento del intersticio del lóbulo inferior derecho. Nódulo calcificado de 4 mm en el segmento basal lateral derecho, benigno. Atelectasias subsegmentarias basales izquierdas. Esqueleto torácico sin lesiones agresivas evidentes por
Impresión: Tromboembolismo pulmonar de aspecto crónico del lóbulo inferior derecho y ramas segmentarias basales izquierdas, con signos sugerentes de hipertensión pulmonar. Ausencia de la vena pulmonar inferior derecha, posiblemente en contexto de trombosis crónica por bajo flujo. Numerosas arterias bronquiales dilatadas. Ateromatosis de vasos coronarios.